HALLAZGOS: Árbol traqueo- bronquial principal permeable. Se han resuelto las pequeñas áreas de relleno alveolar en los segmentos basales posteriores bilaterales, persisten las opacidades en vidrio esmerilado de distribución subpleural y peribroncovasculares en los lóbulos inferiores, asociadas a bronquiectasias y bronquiolectasias por tracción, de similar cuantía. Opacidades reticulares en el aspecto anterolateral de los lóbulos superiores y en aspecto posterior de ambos lóbulos inferiores asociadas a bronquiolectasias por tracción, que tampoco han variado. No se observa nódulos de morfología sospechosa. Pleura y pericardio sin alteraciones. Grandes vasos mediastínicos de calibre normal. Tronco arterial pulmonar mide 28 mm. Corazón de tamaño normal. No se observan linfonodos mediastínicos aumentados de tamaño. No se identifican lesiones óseas de aspecto agresivo. Cambios degenerativos de columna dorsal. Discreta dilatación del esófago distal.
IMPRESIÓN: Enfermedad pulmonar intersticial difusa con patrón compatible con NSIP fibrosa, con resolución de las pequeñas áreas de condensación y estabilidad del resto del compromiso pulmonar.